Informe de TC de tórax
Hallazgos: Aorta torácica de calibre y trayecto conservados en todos sus segmentos. Tronco de la arteria pulmonar de 26 mm de diámetro. Corazón de tamaño normal. Linfonodos mediastínicos de tamaño normal. Superficies pleurales y pericardio sin alteraciones. Árbol traqueo-bronquial principal permeable. No se observan imágenes de condensación. Pequeño nódulo de 3 mm en segmento basal lateral del lóbulo inferior derecho (imagen 214) Leve vidrio esmerilado subpleural, en porción declive de ambos lóbulos inferiores. Esqueleto torácico sin lesiones traumáticas ni infiltrativas.
Impresión diagnóstica: Pequeño nódulo pulmonar, en lóbulo inferior derecho, de naturaleza indeterminada.